DESCRIPCIÓN DE HALLAZGOS:
Árbol traqueobronquial principal permeable. Divertículos en tráquea proximal a derecha de 11 mm. Pulmones sin imágenes de condensación. Nódulo pulmonar de 5 mm (imagen 105) en segmento posterior del lóbulo superior derecho. Engrosamiento del intersticio axial y septal liso hacia los lóbulos inferiores. Atelectasias bibasales. Derrame pleural laminar bilateral. Pericardio sin alteraciones. Corazón de tamaño normal. Grandes vasos mediastínicos de trayecto y calibre normales. No se observa linfonodos mediastínicos aumentados de tamaño. Esqueleto torácico sin lesiones traumáticas ni infiltrativas.

IMPRESIÓN DIAGNÓSTICA:
Pequeño nódulo pulmonar derecho de naturaleza indeterminada. Derrame de pleural laminar bilateral. Signos de edema pulmonar.